TC de tórax
Hallazgos: Árbol traqueo-bronquial principal permeable. No se observan imágenes de condensación ni nódulos sospechosos. Superficies pleurales y pericardio sin alteraciones. No se observa derrame pleural. Corazón de tamaño normal. Calcificaciones coronarias. Tronco de la arteria pulmonar de calibre normal, mide 20 mm a nivel de la bifurcación. No se observan defectos de llene en el árbol arterial pulmonar compatibles con trombos. Aorta torácica de calibre y trayecto conservados. Ateromatosis calcificada y no calcificada de la aorta y los vasos supraaórticos, con irregularidad de la superficie de las placas del arco y aorta descendente y al menos dos pequeños trombos parietales, uno en el arco y otro en la aorta descendente, a la altura de la arteria pulmonar derecha, hasta 6 mm. En particular, en el tercio proximal de la arteria subclavia izquierda, a 10 mm de su origen, se identifica un defecto de llenado hipodenso que ocupa casi completamente el lumen del vaso, con una extensión de aproximadamente 26 mm, recuperando su lumen a distal aunque con disminución de la densidad del contraste, lo que sugiere llene retrógrado. La arteria vertebral izquierda en su origen está permeable, emerge inmediatamente distal a la oclusión. Restantes grandes vasos mediastínicos de trayecto y calibre normales. No se observan linfonodos mediastínicos ni hiliares aumentados de tamaño. Esqueleto torácico sin lesiones de aspecto agresivo. Contenido hiperdenso en el fondo vesicular que puede corresponder a barro biliar o litiasis y puede ser mejor caracterizado con ultrasonido. Pequeño quiste hepático en lecho vesicular.
Impresión: Oclusión completa por trombo del tercio proximal de la arteria subclavia izquierda. Ateromatosis aortocoronaria, con placas de aspecto vulnerable aórticas y pequeños trombos murales en arco y aorta descendente proximal.